Hallazgos:
Árbol traqueobronquial principal permeable. No se observan imágenes de condensación. Los nódulos del segmento anteromedial del lóbulo inferior izquierdo, de 10 y 9 mm (imagen 223), de mayor tamaño. Nódulo del segmento basal lateral del lóbulo inferior derecho de 5 mm (imagen 197), y nódulos endobronquiales de la língula (imágenes 203, 208 y 214), sin cambios. No han aparecido nuevos nódulos. Leve enfisema paraseptal, de similar extensión. Atelectasia redonda de lóbulo superior izquierdo, sin cambios. No se ha agregado derrame pleural ni pericárdico. Corazón de tamaño normal. Cambios postquirúrgicos de reemplazo valvular aórtico y aorta ascendente. Estabilidad de flap de disección aórtica, con extensión al tronco braquiocefálico, a la arteria subclavia izquierda y a la aorta descendente abdominal, alcanzando los 42 mm de diámetro en la aorta descendente proximal, con trombosis de falso lumen del tronco braquiocefálico y carótida común externa, sin cambios significativos. Colaterales venosas mediastínicas. Restante grandes vasos mediastínicos de calibre y trayecto normales. Reservorio de quimioterapia en la región pectoral derecha, con el extremo distal en la vena cava superior. No se observan linfonodos mediastínicos ni hiliares aumentadas de tamaño. Esqueleto torácico sin lesiones de aspecto agresivo. Alambres de esternotomía alineados y continuos.

Impresión:
Aumento de tamaño de los nódulos del lóbulo inferior izquierdo. Resto del estudio sin cambios significativos que consignar.